TC de tórax
Hallazgos: Vía aérea principal permeable. Tubo traqueal a 30 mm de la carina. Secreciones en el bronquio fuente derecho. Atelectasia de gran parte de los lóbulos inferiores y de la língula, mayores que en examen previo. No se observa focos de condensación. Opacidades en vidrio esmerilado peribroncovasculares en el lóbulo superior derecho y, en menor medida, el lóbulo medio. Derrame pleural actualmente laminar bilateral. No se observa neumotórax. Grandes vasos mediastínicos permeables y de calibre normal. Corazón de tamaño normal. Leve aumento de tamaño de la adenopatía prevascular izquierda, de 9 a 12 mm y de las adenopatías paracardíacas actualmente bilaterales, de 10 a 11 mm. Dos sondas enterales avanzadas a abdomen. Sin lesiones óseas de carácter agresivo. Catéteres yugular derecho y central derecho de inserción periférica con extremos en vena cava superior.
Impresión diagnóstica: Opacidades en vidrio esmerilado del lóbulo superior derecho, de aspecto inflamatorio. Atelectasias bibasales. Derrame pleural laminar bilateral. Pequeñas adenopatías prevascular izquierda y paracardíacas bilaterales.